TC de tórax
Descripción de hallazgos: Examen técnicamente adecuado, con buena opacificación de la arteria pulmonar y sus ramas. No se observan defectos de llene en el árbol arterial pulmonar compatibles con trombos. Tronco de la arteria pulmonar de 49 mm de diámetro. Corazón aumentado de tamaño a expensas de las cámaras cardiacas derechas, sin cambios significativos respeto al estudio previo. Persiste leve cantidad de líquido pericárdico y en mediastino anterior con algunas burbujas de gas, sin cambios significativos respecto al estudio previo. Electrodos epipericardicos, ingresando inmediatamente caudal al xifoides. Grandes vasos mediastínicos sin alteraciones. No se observan linfonodos mediastínicos aumentados de tamaño. Árbol traqueo-bronquial principal permeable. Persisten los focos de condensación que comprometen el lóbulo superior derecho, segmento ápico-posterior de lóbulo superior izquierdo, parte del lóbulo medio, língula y lóbulos inferiores, sin cambios significativos respecto al estudio previo. Densidades nodulares en vidrio esmerilado centro-lobulillares pulmonares bilaterales, que pueden estar en el contexto de hipertensión pulmonar. Aumento del derrame pleural a derecha y leve disminución de este a izquierda. Alambres de cerclaje esternales continuos.
Impresión: Examen sin evidencias de tromboembolismo pulmonar. Aumento del derrame pleural a derecha. Resto del estudio sin cambios significativos respecto al estudio previo.